HALLAZGOS: Árbol traqueo-bronquial principal permeable. Pulmones sin imágenes de condensación ni nódulos mayores de 4 mm. Atelectasias subsegmentarias en língula y lóbulo medio. Superficie pleural y pericardio sin alteraciones. Corazón de tamaño normal. Calcificaciones coronarias. Aorta y tronco de la arteria pulmonar de calibre y trayecto normales. No se observa linfonodos mediastínicos aumentados de tamaño. Esqueleto torácico sin lesiones traumáticas o infiltrativas evidentes. Reservorio subcutáneo de quimioterapia en región pectoral izquierda con catéter ingresando por vena subclavia y extremo distal en tronco braquiocefálico izquierdo.
IMPRESIÓN: Examen sin hallazgos de diseminación secundaria intratorácica. Ateromatosis coronaria.